Tomografía computada de tórax

Hallazgos:
Tráquea y bronquios principales permeables. En el parénquima pulmonar se observan densidades subpleurales en banda bilaterales, que revierten parcialmente en posición prono. Nódulo no calcificado, de 5 mm, periférico en el segmento basal lateral del lóbulo inferior izquierdo. No se observa derrame pleural. En mediastino no hay evidentes adenopatías. Aorta y arteria pulmonar de calibre normal. Corazón de tamaño normal. No observo alteraciones pericárdicas.

Impresión:
Pequeño nódulo pulmonar de aspecto tomográfico indeterminado. Resto sin hallazgos de carácter patológico significativo.